Tomografía computada de tórax
Descripción de hallazgos: Examen técnicamente adecuado, con buena opacificación de la arteria pulmonar y sus ramas. No se observan defectos de llene en el árbol arterial pulmonar compatibles con trombos. Tronco de la arteria pulmonar de 25 mm de diámetro. Cámaras cardiacas de tamaño conservado, con relación VD/VI < 1. Calcificaciones coronarias. Grandes vasos mediastínicos de trayecto y calibre normales. Ateromatosis aórtica y de vasos supraaórticos. Adenopatías diafragmáticas anteriores y axilares bilaterales de similar tamaño. Árbol traqueo-bronquial principal permeable. Pulmones adecuadamente insuflados, sin imágenes de condensación. Persisten los nódulos sólidos de hasta 4 mm observados en el segmento apical del lóbulo superior derecho (imagen 84) y en el segmento inferior de la língula (imagen 195), con aparición de un nódulo de 3 mm en el segmento superior del lóbulo inferior derecho (imagen 186). Bandas atelectásicas subsegmentarias basales izquierdas. Imagen quística aérea de 11 mm en el lóbulo medio, sin cambios. Esqueleto torácico sin lesiones infiltrativas evidentes. Fracturas consolidadas de los arcos costales 8° y 9° izquierdos.
Impresión: Examen sin evidencias de tromboembolia pulmonar. Pequeños nódulos pulmonares bilaterales, indeterminados. Ateromatosis aórtica, supraaórtica y de coronarias. Adenopatías axilares derechas y diafragmáticas anteriores, estables.